Tomografía computada de tórax

Descripción de hallazgos:
Árbol tráqueo-bronquial principal permeable. Grandes vasos mediastínicos sin alteraciones, salvo algunas placas calcificadas en el arco aórtico. Cámaras cardíacas de tamaño normal. No se observa nodulos o masas pulmonares. Neumotórax laminar a derecha.